Tomografía computada de tórax
Hallazgos: Tráquea y bronquios permeables. Tubo de traqueostomía bien posicionado. En el parénquima pulmonar se han agregado opacidades de relleno alveolar en el segmento posterior del lóbulo superior derecho, lateral del lóbulo medio y segmento basal posterior y lateral del lóbulo inferior asociado a opacidades lineales de aspecto atelectásico subsegmentario. Leve condensación subpleural en el lóbulo inferior izquierdo. Leve derrame pleural derecho. Al correlacionar con estudio anterior ha disminuido el neumo-mediastino y el enfisema de las partes blandas. Corazón y grandes vasos sin cambios. Linfonodos mediastínicos e hiliares aumentados de tamaño, posiblemente reactivos. Adyacente a la tráquea y el esófago en la región superior se observa aumento de densidad del tejido adiposo del mediastino, de aspecto inflamatorio, que se sugiere controlar. No se observan colecciones definidas a este nivel.
Impresión: Condensación pulmonar derecha, que puede corresponder a un compromiso infeccioso. Leve derrame pleural derecho laminar. Disminución del neumo-mediastino y enfisema de las partes blandas al correlacionar con radiografías previas. Aumento de densidad del mediastino superior rodeando la tráquea y el esófago de aspecto inflamatorio. Se sugiere controlar.